INFORME DE TC DE TÓRAX

HALLAZGOS:
Pulmones hipoinsuflados. Tráquea y bronquios permeables. Opacidades de aspecto atelectásico en los lóbulo superiores, con algunas opacidades lineales periféricas en las regiones anteriores, inespecíficas. Leve a moderado derrame pleural izquierdo asociado a condensación en el lóbulo inferior. Leve condensación basal pulmonar posterior derecha. Corazón parcialmente evaluable,

IMPRESIÓN DIAGNÓSTICA:
Ateromatosis aórtica y de arterias coronarias. No se observan linfonodos hiliares o mediastínicos aumentados de tamaño. Tubo de traqueostomía bien situado. Fracturas costales múltiples bilaterales.